TC de tórax
Hallazgos: Árbol traqueo-bronquial principal permeable. No se observan imágenes de condensación. Escaso enfisema centrolobulillar bilateral. Los pequeños nódulos pulmonares previamente descritos de hasta 4 mm no han variado en número ni tamaño. Superficies pleurales y pericardio sin alteraciones. Corazón de tamaño normal. Grandes vasos mediastínicos de trayecto y calibre normales. El tronco de la arteria pulmonar mide 24 mm, la raíz de la Aorta mide 34 mm. . No se observan linfonodos mediastínicos aumentados de tamaño. Linfonodo hiliar izquierdo calcificado. Esqueleto torácico sin lesiones destructivas. Bocio tiroideo
Impresión diagnóstica: Pequeños nódulos pulmonares de naturaleza indeterminada, estables. Mínimo enfisema pulmonar. Bocio difuso-.